Descripción de hallazgos: Aorta torácica se observa elongada, mide 3,8 cm en la porción ascendente y 2,8 en la porción descendente, presenta ateromatosis parietal en toda su extensión a placas mixtas de superficie lisa, que no comprometen el lumen, cercano a la unión tóraco-abdominal, llama la atención una placa blanda polipoidea, de superficie irregular, de 7 mm de espesor. Troncos supraaórticos de calibre normal. Tronco celíaco y arteria mesentérica superior de calibre normal, al igual que la arteria renal derecha. La arteria renal izquierda presenta una estenosis de aproximadamente un 60% del lumen a nivel del ostium con dilatación post estenótica, y un flap de disección en su tercio distal, existe buena representación angiográfica de las arterias segmentarias e impregnación cortical simétrica y precoz de ambos parénquimas renales. Arteria mesentérica inferior de calibre normal. Como variante anatómica hay vena cava inferior izquierda persistente. Calcificaciones en arterias coronarias. Corazón de tamaño normal. Hipertrofia concéntrica del miocardio ventricular izquierdo, que alcanza un espesor aproximado de 18 mm en diástole. No hay alteraciones pericárdicas. En el parénquima pulmonar se advierten dos pequeñas opacidades nodulares en “vidrio esmerilado” de 6 mm, en lóbulo superior y plano cisural menor a derecha, escaso enfisema de distribución paraseptal en lóbulos superiores. No observo derrame pleural.
Impresión: Ateromatosis aórtica. Placa de riesgo en aorta descendente. No observo signos de disección, hematoma intramural ni úlcera penetrante. Estenosis ostial moderada de la arteria renal izquierda, asociada a disección de su tercio distal, no hay evidencia de isquemia renal actual. Pequeños nódulos pulmonares en “vidrio esmerilado”, se podria controlar con tomografía computada en 3 - 6 meses.